Tomografía computada de tórax
Descripción de hallazgos: Arbol traqueobronquial principal permeable. Enfermedad pulmonar intersticial difusa con patrón predominante reticular intralobulillar y signos de fibrosis (bronquiolectasias por tracción, panal y disminución de volumen. En el plano axial la distribución es principalmente periférica y en el eje craneo caudal, predominantemente basal. Nódulo pulmonar de 8 mm, de contornos espiculados ubicado en lóbulo medio, adyacente a la cisura menor. Nódulo subpleural de 6 mm ubicado en segmento posterior del lóbulo superior derecho. Tronco arterial braquiocefálico derecho tortuoso. La aorta ascendente mide 30 mm de diámetro. El tronco de la arteria pulmonar mide 32 mm de diámetro a 1 cm de las válvulas. Corazón aumentado de tamaño. No se observa derrame pericárdico. Linfonodos paratraqueales derechos, prevasculares, subaórticos y subcarinales, aumentados de tamaño, el mayor mide hasta 13 mm. Vesícula biliar de paredes parcialmente calcificadas, con cálculo de paredes calcificadas en su interior. Quistes renales simples bilaterales.
Impresión diagnóstica: Enfermedad pulmonar intersticial difusa, con patrón UIP. Nódulo pulmonar espiculado de lóbulo medio , sospechoso.de lesion neoplásica. Cardiomegalia. Tronco de la arteria pulmonar discretamente dilatado Colelitiasis. Quistes renales simples bilaterales.